Informe de TC de tórax
Hallazgos: Árbol traqueo bronquial principal permeable. Grandes vasos mediastínicos de trayecto y calibre normal. Pulmones bien insuflados, sin sombras de condensación. Nódulo de 3mm en segmento basal posterior de LII, que retrospectivamente ya se encontraba en examen previo. Bandas atelectásicas en lóbulo superior e inferior izquierdo, y en lóbulo medio. No observo adenopatías mediastínicas. No se observa derrame pleural. Corazón de tamaño normal.
Impresión: Pequeño nódulo pulmonar de naturaleza indeterminada.